TC de tórax
Hallazgos: Árbol tráqueo-bronquial principal de calibre normal. Actualmente se aprecian tenues opacidades en vidrio esmerilado, mal delimitadas y con menor densidad que en el estudio previo. Ya no se identifican áreas de bronquiectasias por tracción. No se identifican nódulos pulmonares mayores de 3 mm. No se observa derrame pleural. No se observa linfonodos mediastínicos aumentados de tamaño. Grandes vasos mediastínicos de trayecto y calibre normales. Corazón de tamaño normal. Sin derrame pericárdico. Tiroides de tamaño difusamente aumentado.
Impresión diagnóstica: Enfermedad pulmonar difusa con regresión casi completa del compromiso parenquimatoso. Bocio difuso.